Informe de TC de tórax

Hallazgos:
Grandes vasos mediastínicos de calibre conservado, con placas de ateroma calcificadas parietales aórticas, que comprometen la región sinusal en la raíz aórtica, el arco y aorta descendente. No se observa compromiso significativo de la aorta ascendente tubular. Troncos supraaórticos y arterias coronarias con calcificaciones parietales. Corazón de tamaño normal. No se identifican linfonodos mediastínicos aumentados de tamaño. Vía aérea principal permeable. No se observa focos de condensación ni nódulos pulmonares sospechosos.

Impresión:
Ateromatosis aórtica, de troncos supraaórticos y arterias coronarias según lo descrito.